Hallazgos:
Examen técnicamente adecuado, con buena opacificación de la arteria pulmonar y sus ramas. No se observan defectos de llene en el árbol arterial pulmonar compatibles con trombos. Tronco de la arteria pulmonar de 23 mm de diámetro. Cámaras cardiacas de tamaño conservado, con relación VD/VI < 1. Grandes vasos mediastínicos de calibre y trayecto normal. Tenues escasas placas parietales calcificadas en arco aórtico y segmento descendente. No se observan linfonodos mediastínicos aumentados de tamaño. Superficies pleurales y pericardio sin alteraciones. Árbol traqueo-bronquial principal permeable. Pulmones adecuadamente insuflados, sin imágenes de condensación. Opacidades subpleurales basales derechas de aspecto atelectásico. No se observan nódulos pulmonares mayores de 5 mm de aspecto sospechoso. Pequeño nódulos sólidos de entre 3 y 4 mm en el lóbulo medio (imagen 157 y 175) y en el segmento basal posterior del lóbulo inferior derecho (imagen 215). Nódulo subpleural parcialmente calcificado en el segmento anterior del lóbulo superior derecho de 4 mm, de aspecto benigno (imagen 137). Quiste aéreo de pared fina de 11 mm de diámetro en el segmento basal anterior del lóbulo inferior derecho (imagen 210), inespecífico. No se observan linfonodos mediastínicos, hiliares ni axilares aumentados de tamaño. Esqueleto torácico sin lesiones destructivas evidentes.

Impresión:
Examen sin evidencia de tromboembolismo pulmonar. Pequeños nódulos pulmonares, inespecíficos.